Tomografía computada de tórax
Hallazgos: Tráquea y bronquios de calibre normal, permeables. Persisten micronódulos de distribución perilinfática bilaterales, de predominio en lóbulo inferior izquierdo sin variaciones significativas. No se han agregado áreas de condensación. Sin evidencias de derrame pleural. Corazón de tamaño y configuración normales. Arteria pulmonar de calibre normal. Aorta de calibre y trayecto normales. Leve disminución de tamaño de las adenopatías mediastínicas, cervicales bajas e hiliares bilaterales, de hasta 22 mm la mayor en la actualidad siendo previamente 27 mm. Adenopatía aislada adyacente al tronco celíaco, sin cambios. No se identifica lesiones óseas destructivas.
Impresión: Leve disminución de tamaño de las adenopatías respecto del control previo. Patrón micronodular pulmonar bilateral sin variaciones significativas.